Informe de TC de tórax

Descripción de hallazgos:
Vía aérea central principal permeable. Disminución de volumen de ambos lóbulos superiores, con presencia de bronquiectasias, nódulos pulmonares parcialmente calcificados y algunas bandas parenquimatosas también con calcificaciones, de aspecto cicatricial. Pequeños focos de condensación y relleno alveolar en regiones apicales y en segmento superior del lóbulo inferior derecho, en este último también se observa la presencia de un nódulo cavitado de 11 mm y otros pequeños nódulos satélites de hasta 5 mm de configuración tipo árbol en brote. Grandes vasos mediastínicos de calibre y trayecto normales. Corazón de tamaño normal. Superficies pleurales y pericardio sin alteraciones. No identifico linfonodos mediastínicos mayores de 10 mm. Esqueleto torácico sin lesiones agresivas.

Impresión:
Pequeños focos relleno alveolar y un nódulo cavitado, que comprometen regiones apicales y el segmento superior del lóbulo inferior derecho, de aspecto inflamatorio infeccioso. Dado el antecedente, considerar compromiso activo por TBC. Blandas atelectásica y bronquiectasias en ambos lóbulos superiores, de aspecto cicatricial.